TC DE TÓRAX
HALLAZGOS: Tráquea y bronquios permeables, de calibre normal. No se observan nódulos sospechosos. Focos de ocupación del espacio aéreo periféricos, asociado a reticulación y dilatación bronquiolar , de intervención parcheada, que predominan en la región media y superiores. En la región inferior se observa una leve reticulado subpleural. Superficies pleurales normales, sin derrame. Grandes vasos del mediastino de trayecto y calibre normal. Corazón de tamaño normal. No se observan adenopatías hiliares o mediastínicas. Tiroides levemente aumentado de volumen. No se observan lesiones óseas.
IMPRESIÓN DIAGNÓSTICA: Examen sin hallazgos sugerentes de diseminación de su enfermedad del tórax. Patrón intersticial periférico parcheado que sugiere toxicidad a quimioterapia.